INFORME DE TC DE TÓRAX

DESCRIPCIÓN DE HALLAZGOS:
Pulmones hiperinsuflados, sin masas, nódulos ni imágenes de condensación. Alteración difusa de arquitectura pulmonar caracterizada por opacidad reticular, bronquiectasias por tracción, y trazas de enfisema, sin cambios. Escaso derrame pleural bilateral, sin evidencia de organización. No se demostró adenopatía mediastínica. Adenopatía hiliar derecha de 10 mm. , que no ha variado respecto control previo. Corazón y vasos mediastínicos de calibre y trayecto normal, electrodos epicárdicos en relación al aurícula derecha y VI. No hay derrame pericárdico.

IMPRESIÓN:
Sin evidencia de diseminación torácica. Leve derrame pleural bilateral. Mínimo enfisema asociado a bronquiolitis respiratoria con fibrosis, sin variaciones. Adenopatía hiliar derecha aislada, posiblemente reactiva.